TC DE TÓRAX

HALLAZGOS:
Aorta torácica permeable y de calibre normal, no se observa flap de disección, hematoma parietal ni cambios inflamatorios perivasculares. Placas de ateroma no calcificadas de superficie irregular en la aorta descendente. Troncos supraaórticos permeables y de calibre normal. Corazón de tamaño normal, no se observa derrame pericárdico. Calcificaciones en arterias coronarias. Tronco de la arteria pulmonar de calibre normal, permeable, así como sus ramas principales. No se observaron adenopatías ni derrame pleural. Várices periesofágicas. Leve engrosamiento trilaminar concéntrico con hiperrealce de la superficie endoluminal del esófago distal. Vía aérea principal permeable. Discreta dilatación bronquiolar cilíndrica en los lóbulos inferiores. No se observa focos de condensación ni nódulos de carácter sospechoso. Focos de vidrio esmerilado parcheados peribroncovasculares en elaspecto medial del pulmón derecho, algo mayores en las bases. Sin lesiones óseas de carácter agresivo.

IMPRESIÓN DIAGNÓSTICA:
Focos de vidrio esmerilado pulmonares derechos, que pueden corresponder a áreas de hemorragia alveolar o ser de origen inflamatorio. Ateromatosis aortocoronaria. Várices periesofágicas y signos inflamatorios del esófago distal.